Tomografía computada de tórax

Hallazgos:
Artefactos de movimiento que limitan parcialmente la evaluación. No se observan focos de condensación ni nódulos mayores de 4 mm. Granuloma calcificado en el pulmón izquierdo. Banda atelectásicas basales posteriores bilaterales. Superficies pleurales sin engrosamientos o derrame. Aorta torácica y arteria pulmonar de calibre conservado. Placas de calcio de la pared aórtica y arterias coronarias. Corazón aumentado de tamaño. Gruesas calcificaciones en el anillo de la válvula mitral. No se observan adenopatías hiliares o mediastínicas. Linfonodos cervicales inferiores y axilares normales. Fractura por aplastamiento de T4.

Impresión:
Atelectasias basales bilaterales. Cardiomegalia. Aterosclerosis aórtica y coronaria